Descripción de hallazgos: No se observa derrame pleural. En la base del hemitórax derecha se observa unas bandas densas de aspecto residual, asociadas a engrosamiento de la superficie pleural. También se observa engrosamiento nodular de los planos cisurales. Opacidad focal de 8 mm de diámetro con pequeño broncograma en su interior en el segmento anterior del lóbulo superior derecho. Nodulo de 5 mm en el segmento posterior del lóbulo superior derecho. En la periferia de este segmento se observa también algunas densidades centro-lobulillares con morfología en árbol en brote, que posiblemente corresponden a impactación mucosa de la vía aérea pequeña. El árbol traqueo bronquial principal se observa permeable. No se observa linfonodos mediastínicos aumentados de tamaño. Cámaras cardiacas de tamaño normal.
Impresión diagnóstica: Lesiones de aspecto residual en la base del hemitórax derecho. Opacidad focal del segmento anterior del lóbulo superior derecho ¿foco neumónico organizado residual? Nodulo de naturaleza indeterminada en el segmento posterior del lobulo superior derecho.